TC de tórax

Descripción de hallazgos:
Tráquea y bronquios principales permeables. Continúa la mejoría del compromiso pulmonar bilateral, las áreas de ocupación del espacio aéreo ahora corresponden sólo a vidrio esmerilado y no se observa condensaciones y bandas parenquimatosas retráctiles; también se ha recuperado el volumen pulmonar y el calibre bronquial en los lóbulos inferiores. Las imágenes quísticas parenquimatosas periféricas bilaterales persisten de similar extensión, aunque menos definidas. Los nódulos centrolobulillares en vidrio esmerilado de los lóbulos superiores no han variado. No se observa neumotórax ni derrame pleural. Grandes vasos mediastínicos de calibre normal, con calcificaciones parietales en la aorta. Corazón de tamaño normal, pequeñas calcificaciones coronarias. No se observa derrame pericárdico. Leve aumento difuso de tamaño la glándula tiroides. No se observan adenopatías ni lesiones óseas de carácter agresivo. Sin otros hallazgos significativos que consignar.